Informe de TC de tórax
Hallazgos: Se logra adecuado contraste a nivel de arteria pulmonar y ramas segmentarias. Se observa defecto de llene sugerente de trombo en rama posterior del lóbulo superior derecho. Arteria pulmonar a nivel de la bifurcación de calibre normal (26 mm) . Arterias bronquiales levemente dilatadas. Cámaras cardiacas de tamaño normal, sin desviación de septo y con relación VD/VI igual a 1. Árbol tráqueo-bronquial principal permeable. Grandes vasos mediastínicos de trayecto y calibre normal. Pulmones bien insuflados, sin imágenes de condensación ni nódulos. Bandas atelectásicas en LID y LSI: No se observa derrame pleural. No se observa linfonodos mediastínicos aumentados de tamaño.
Impresión: Tromboembolismo pulmonar segmentario sin signos categóricos de sobrecarga cardiaca derecha.